TC de tórax

Hallazgos:
Aorta y arteria pulmonar de calibre normales. Corazón de tamaño levemente aumentado. No hay adenopatías mediastínicas hiliares ni supraclaviculares. Pulmones insuflados, sin evidencias de condensación ni atelectasia, tampoco observo masas pulmonares. No se demuestra lesiones óseas sospechosas.

Impresión:
Leve cardiomegalia.